Informe de TC de tórax

Hallazgos:
Bronquios principales permeables. En el parénquima pulmonar no se identifican focos de condensación. Nódulo de 4 mm, localizado en el segmento anterior de lóbulo superior izquierdo (Imagen 125), en el segmento lateral del lóbulo medio (Imagen 188) y otro pequeño nódulo sólido en segmento anterior de lóbulo superior izquierdo (Imagen 134). Nódulo de 4 mm en el lóbulo superior izquierdo (imagen 126). Todos los nódulos nombrados anteriormente se observan de similares características a estudio previo. Persiste pequeña área focal periférica de vidrio esmerilado en el segmento lateral del lóbulo medio, inespecífica. Superficie pleural y pericárdica sin alteraciones. Corazón de tamaño normal. Grandes vasos mediastínicos permeables, de calibre conservados. Linfonodos mediastínicos de tamaño conservado. En el esqueleto torácico no se observan lesiones destructivas. Secuela de fractura del 7° arco costal anterior izquierdo

Impresión:
Nódulos pulmonares sin cambios con respecto a estudios anteriores.